INFORME DE TC DE TÓRAX

HALLAZGOS:
Árbol traqueo-bronquial principal permeable. Leve enfisema paraseptal mayor hacia ápices. Atenuación en vidrio esmerilado distribuido hacia la periferia de ambos lóbulos inferiores y lóbulo medio, asociado a retículo y bronquielectasias por tracción basal derecha y microquistes. Bandas parenquimatosas basales derechas. Superficies pleurales y pericardio sin alteraciones. Corazón de tamaño normal. Grandes vasos mediastínicos de trayecto y calibre normales. No se observan linfonodos mediastínicos aumentados de tamaño. Esqueleto torácico sin lesiones traumáticas ni infiltrativas evidentes.

IMPRESIÓN:
Enfisema pulmonar. Enfermedad intersticial difusa, que puede estar relacionado al tabaco o en contexto de su colagenopatía.